Informe de TC de tórax
Hallazgos: Árbol traqueo-bronquial principal permeable. Pulmones sin imágenes de condensación ni nódulos sospechosos. No se observa derrame pleural. Leve derrame pericárdico. Corazón de tamaño aumentado a expensas de crecimiento de ambas aurículas. Grandes vasos mediastínicos de trayecto y calibre normales. No se observan linfonodos mediastínicos aumentados de tamaño. Esqueleto torácico sin lesiones traumáticas ni destructivas.
Impresión diagnóstica: Leve derrame pericárdico. Cardiomegalia con crecimiento biauricular.